Tomografía computada de tórax

Hallazgos:
Examen técnicamente adecuado, con buena opacificación de la arteria pulmonar y sus ramas. No se observan defectos de llene en el árbol arterial pulmonar compatibles con trombos. Tronco de la arteria pulmonar de 23mm de diámetro. Cámaras cardiacas de tamaño conservado, con relación VD/VI < 1. Grandes vasos mediastínicos sin alteraciones. No se observan linfonodos mediastínicos aumentados de tamaño. Superficies pleurales y pericardio sin alteraciones. Persiste leve derrame pleural izquierdo. Árbol traqueo-bronquial principal permeable. Banda cicatricial apical derecha. La extensa condensación y aumento de atenuación en vidrio esmerilado del LII no ha mostrado variaciones significativas. Signos de mastectomía derecha con prótesis mamaria. Esqueleto torácico sin lesiones.

Impresión:
Examen sin evidencias de tromboembolismo pulmonar. Resto de examen sin variaciones significativas respecto a estudios previos.